Informe de TC de tórax

Descripción de hallazgos:
Árbol traqueo-bronquial principal permeable. Tubo endotraqueal a 13 mm de la carina. Múltiples focos de condensación y relleno alveolar bilaterales, de predominio en lóbulos inferiores. Vidrio esmerilado parcheado, de predominio en lóbulos superiores, asociado a engrosamiento septal. Moderado derrame pleural bilateral, mayor a derecha. No se observa neumotórax. Corazón de tamaño normal. Pericardio sin alteraciones. Grandes vasos mediastínicos de trayecto y calibre normales. El tronco de la arteria pulmonar mide 28 mm. Ateromatosis calcificada aorto-coronaria. No se observan linfonodos mediastínicos aumentados de tamaño. Esqueleto torácico sin lesiones. Sonda enteral con extremo distal infradiafragmático. Catéter yugular derecho con extremo distal en vena cava superior.

Impresión:
Hallazgos compatibles con neumonia multifocal. Moderado derrame pleural bilateral. Tubo endotraqueal en posición baja. Ateromatosis calcificada aorto-coronaria.